HALLAZGOS:
Árbol tráqueo-bronquial principal permeable. Se ha retirado Tubo endotraqueal. Corazón de tamaño normal. Aorta de calibre normal. Vena cava superior permeable. Ha disminuido considerablemente de tamaño el foco de condensación del lóbulo inferior izquierdo, actualmente se identifica un pequeño foco de condensación en el segmento superior del LII, con una cavidad central de 18 mm de diámetro mayor. Finas opacidades lineales bibasales que pueden corresponder a fenómenos de hipoventilación. Los múltiples focos en vidrio esmerilado han disminuido en tamaño y densidad, identificando tenues opacidades parcheadas en ambos lobulos superiores. No se observa derrame pleural ni neumotórax. Linfonodos mediastínicos menores de 10 mm. Hepatomegalia y esteatosis hepática.

IMPRESIÓN:
Control de condensación lobar inferior izquierda de menor tamaño que estudio previo, con un área cavitada. Regresión de focos de vidrio esmerilado bilaterales.